Informe de TC de tórax

Hallazgos:
Árbol traqueo-bronquial principal permeable. Leve engrosamiento bronquial difuso. Pulmones con focos de condensación y algunas opacidades en vidrio esmerilado parcheadas, bilaterales con de predominio periférico, con algunas áreas de engrosamiento septal en morfología de empedrado. Presenta predominio hacia los lóbulos superior e inferior derecho. No se identifica derrame pleural. Pericardio sin alteraciones. Corazón de tamaño normal. Dilatación aneurismática de la aorta ascendente de hasta 41 mm, sin cambios. Tronco arteria pulmonar de 22 mm de diámetro. Ateromatosis calcificada aórtica. Recambio de valvular aórtico. Linfonodos mediastínicos de tamaño normal. Esqueleto torácico sin lesiones de aspecto agresivo. Alambres de monitorización epipericárdicos y suturas metálicas esternales continuas.

Impresión:
Neumonía multifocal con patrón típico para CoVID 19. Dilatación aneurismática de aorta ascendente, sin cambios. Ateromatosis calcificada aórtica.